TC de tórax
Descripción de hallazgos: Vía aérea principal permeable. No se observa nódulos pulmonares. Los focos de relleno alveolar periféricos del lóbulo inferior derecho actualmente corresponden a áreas de vidrio esmerilado. Han disminuido las bandas parenquimatosas gruesas, el vidrio esmerilado y el engrosamiento septal periférico de las bases pulmonares. No se observa derrame pleural. Grandes vasos mediastínicos permeables. Reservorio de quimioterapia subcutáneo en pared torácica anterior derecha, con extremo de catéter insinuado en aurícula derecha. Corazón de tamaño normal. No se observa derrame pericárdico. No se identificaron adenopatías. Sin lesiones óseas de carácter agresivo.
Impresión: Sin evidencias de diseminación torácica. Disminución de los focos de condensación basales derechos. Signos de enfermedad pulmonar intersticial con patrón indeterminado, en disminución.